INFORME DE TC DE TÓRAX

HALLAZGOS:
Traquea y bronquios principales permeables, de calibre conservado. No se observan nódulos ni focos de condensación. Áreas con patrón en mosaico de perfusión en língula, segmento apicoposterior del LSI y superior del lóbulo inferior izquierdo, asociado a bronquiectasias cilindricas e impactación mucosa de bronquios subsegmentarios. Pequeño quiste enfisematoso en segmento basal lateral del LID. Grandes vasos mediastínicos de calibre conservado. La arteria pulmonar mide 25 mm, la aorta ascendente 29 mm y la descendente 22 mm. Calcificaciones parietales aórticas. No se observan linfonodos mediastínicos, hiliares ni parietales aumentados de tamaño. Corazón de tamaño normal. Sonda de gastrostomia con extremo distal en cuerpo gástrico.

IMPRESIÓN:
Examen sin evidencia de diseminación intratoracica de su patología de base. Signos sugerentes de enfermedad de la via aérea pequeña. Ateromatosis aortica.